Hallazgos: Examen técnicamente adecuado, con buena opacificación de la arteria pulmonar y sus ramas. No se observan defectos de llene en el árbol arterial pulmonar compatibles con trombos. Tronco de la arteria pulmonar de 28 mm de diámetro. Cámaras cardiacas de tamaño conservado, con relación VD/VI < 1. Grandes vasos mediastínicos sin alteraciones. No se observan linfonodos mediastínicos aumentados de tamaño. Superficies pleurales y pericardio sin alteraciones. Árbol traqueo-bronquial principal permeable. Múltiples opacidades de distribución principal peribroncovascular, mayor hacia los lóbulos superiores, Foco de condensación basal posterior derecho. Se identifican otras atelectasias subsegmentarias basales izquierdas. Lesiones nodulares calcificadas de hasta 7 mm en el lóbulo inferior izquierdo, de aspecto benigno. Esqueleto torácico sin lesiones traumáticas ni infiltrativas evidentes.
Impresión diagnóstica: Examen sin evidencias de tromboembolismo pulmonar. Foco de condensación basal posterior derecho, que puede corresponder a un foco de nuemonía o atelectasia. Múltiples focos en vidrio esmerilado de distribución peribroncovascular, considerar patología inflamatoria/infecciosa. Pequeños nódulos pulmonares calcificados basales izquierdos, de aspecto benigno.